Tomografía computada de tórax
Hallazgos: Árbol traqueo-bronquial principal permeable con secreciones mucosas. Nódulos y masas pulmonares bilaterales con distribución al azar, de distintos tamaños, algunas confluentes, las de mayor tamaño ubicadas a derecha. En la língula se observa una condensación de bordes nodulares y densidad heterogénea, de morfología triangular, con base pleural. Áreas de vidrio esmerilado y engrosamiento septal en la región medial del lóbulo inferior derecho. Leve derrame pleural derecho y laminar a izquierda, catéter de drenaje pleural en receso costofrénico izquierdo. Escasas burbujas de gas en el espacio pleural izquierdo. Severo derrame pericárdico, con densidad de agua. Calcificación lineal del pericardio. Grandes vasos mediastínicos de trayecto normales. Ateromatosis aórtica y de vasos coronarios. Adenopatías mediastínicas e hiliares bilaterales, de hasta 17 mm. Esqueleto torácico sin lesiones infiltrativas ni traumáticas. Nódulo tiroideo izquierdo hiperdenso de 10 mm de diámetro.
Impresión: Masas y nódulos pulmonares bilaterales compatibles con metástasis. Signos de linfangitis carcinomatosa. Foco de condensación lingular, que puede corresponder a infarto pulmonar. Adenopatías mediastínicas e hiliares bilaterales. Severo derrame pericárdico. Leve derrame pleural derecho y laminar a izquierdo. Ateromatosis aórtica y coronaria. Nódulo tiroideo izquierdo.